TOMOGRAFÍA COMPUTADA DE TÓRAX

HALLAZGOS:
Examen técnicamente adecuado, con buena opacificación de la arteria pulmonar y sus ramas principales. No se observan defectos de llene en el árbol arterial pulmonar compatibles con trombos. Tronco de la arteria pulmonar de 32 mm de diámetro. Cardiomegalia a expensas de ambas aurículas, con relación VD/VI menor a 1. No se observa derrame pericárdico. Ateromatosis aórtica, de vasos supra aórticos y de arterias coronarias. Imágenes hipodensas en vena yugular derecha, que pueden corresponder a artefacto de flujo. No se observan linfonodos mediastínicos aumentados de tamaño. Moderado derrame pleural izquierdo. No se observa derrame pleural derecho. Árbol traqueo-bronquial principal permeable. Atelectasia - condensación en lóbulo inferior izquierdo. Enfisema centrolobulillar confluente y paraseptal. En el esqueleto torácico no se observan lesiones destructivas. Pequeña imagen esclerótica en arco anterior del quinto arco costal izquierdo que mide 7 mm, inespecífica.

IMPRESIÓN:
Examen sin evidencias de tromboembolismo pulmonar. Moderado derrame pleural izquierdo. Atelectasia - condensación en lóbulo inferior izquierdo. Cardiomegalia. Dilatación del tronco de la arteria pulmonar. Enfisema centrolobulillar y paraseptal. Ateromatosis aórtica, de vasos supraaórticos y de arterias coronarias.